TC de tórax

Descripción de hallazgos:
Vía aérea principal permeable. Secreciones en el lumen de la tráquea proximal y en bronquios fuentes. Engrosamiento difuso de las paredes bronquiales. Derrame pleural bilateral moderado, mayor a izquierda, no loculado, con densidad de agua. Atelectasia parcial de los lóbulos inferiores. Focos de condensación peribroncovasculares en los segmentos apicales de los lóbulos superiores, otras opacidades alveolares pequeñas periféricas peribroncovasculares en los segmentos posteriores de dichos lóbulos. Leve enfisema pulmonar paraseptal. Grandes vasos mediastínicos permeables, con placas de ateroma predominantemente calcificadas aórticas y en troncos supraaórticos. Corazón de tamaño normal, no se observa derrame pericárdico. Extensas calcificaciones en arterias coronarias. No se identificaron linfonodos mediastínicos mayores de 10 mm. Catéter yugular derecho con extremo distal en la unión cavo atrial. Marcapasos en hemitórax izquierdo, con extremo de electrodo en el tercio apical del VD. No se observan lesiones óseas de carácter agresivo.

Impresión:
Moderado derrame pleural bilateral, mayor a izquierda. Pequeños focos de condensación en lóbulos superiores, posiblemente origen inflamatorio. Enfisema pulmonar. Ateromatosis aortocoronaria.